Hallazgos:
Examen técnicamente adecuado, con opacificación apropiada de la arteria pulmonar y sus ramas. Se observan defectos de llenado centrales en los orígenes de las arterias segmentarias del LSD y para los segmentos basales del LID compatibles con trombos, con extensión a ramas subsegmentarias y también subsegmentarios en la língula, compatibles con trombos. Tronco de la arteria pulmonar mide 25 mm de diámetro. Aorta de calibre normal con escasa ateromatosis, también visible en arteria subclavia izquierda. Cámaras cardiacas de tamaño conservado, con relación VD/VI < 1. Pequeñas placas calcificadas en el territorio de la arteria coronaria izquierda. Árbol traqueo-bronquial principal permeable. Focos de condensación en todos los lóbulos pulmonares, de distribución periférica, con mayor compromiso a derecha, rodeados de opacidades en vidrio esmerilado. En los lóbulos inferiores se observan densidades arciformes y leve dilatación bronquiolar en relación a las zonas comprometidas. Enfisema paraseptal leve y centroacinar moderado. No se observa derrame pleural ni pericárdico. No se observan linfonodos mediastínicos aumentados de tamaño. Esqueleto torácico sin lesiones de aspecto agresivo. Algunos cambios degenerativos en la columna cervical baja.

Impresión:
Tromboembolismo pulmonar agudo bilateral, sin signos de sobrecarga ventricular derecha. Neumonía multifocal con patrón altamente sugerente de COVID-19. Enfisema pulmonar. Ateromatosis aórtica y coronaria.